Informe de TC de tórax

Descripción de hallazgos:
Tráquea y bronquios principales permeables, de calibre conservado. Parénquima pulmonar de estructura normal, sin focos de condensación. Se observan pequeños nódulos pulmonares menores de 3 mm sin cambios. No se observa derrame pleural. Grandes vasos de trayecto conservado. La aorta ascendente mide 29 mm y la descendente mide 20 mm. Se observa variante anatómica de la arteria vertebral izquierda con su nacimiento a nivel del arco aórtico. El tronco de la arteria pulmonar mide 20 mm. Corazón de tamaño conservado. Pericardio sin alteraciones. No observo adenopatías mediastínicas, hiliares ni parietales. Prótesis mamaria izquierda. Esófago aumentado de calibre.

Impresión diagnóstica:
Examen sin cambios al comparar con estudio anterior.